INFORME DE TC DE TÓRAX

DESCRIPCIÓN DE HALLAZGOS:
Examen técnicamente adecuado, con buena opacificación de la arteria pulmonar y sus ramas. Defecto de llene hipodenso en las ramas pulmonares arteriales interlobar derecha, ascendente derecha, segmentarias basales derechas, del segmento superior del lóbulo inferior derecho, segmento anterior del lóbulo superior derecho, segmento ápicoposterior del lóbulo superior izquierdo, subsegmentarias basales izquierdas y segmento lingular. Al menos el trombos de la rama interlobar derecha impresiona de aspecto antuguo. Tronco de la arteria pulmonar de 26mm de diámetro. Relación VD/VI < 1. Grandes vasos mediastínicos de calibre normal. No se observan linfonodos mediastínicos aumentados de tamaño. Corazón de tamaño normal. No se observa derrame pleural ni pericárdico. Árbol traqueo-bronquial principal permeable. Pulmones hipoinsuflados, sin imágenes de condensación ni nódulos de aspecto sospechoso. Esqueleto torácico sin lesiones relevantes.

IMPRESIÓN DIAGNÓSTICA:
Extenso tromboembolismo pulmonar bilateral, de ramas lobares, segmentarias y subsegmentarias.